TOMOGRAFÍA COMPUTADA DE TÓRAX
HALLAZGOS: Vía aérea principal permeable. No se observa imágenes de condensación. Algunos nódulos pulmonares bilaterales, el mayor de 4 mm en segmento basal posterior del lóbulo inferior izquierdo. Enfisema pulmonar centrolobulillar y paraseptal, de predominio en lóbulos superiores. Aumento de calibre de la aorta ascendente hasta 42 mm. Tronco de la arteria pulmonar de calibre normal. Corazón de tamaño normal. Algunos linfonodos supraclaviculares izquierdos y mediastínicos bialterales menores de 10 mm, calcificados en la región subcarinal. Fractura conminuta del tercio medio de la clavícula derecha. Fracturas levemente desplazadas del 1ro al 8vo arco costales derechos y del 1ro al 5to arcos a izquierda, con el 2do y el 3ro derechos y 2do arco izquierdo fracturados en dos partes.
IMPRESIÓN DIAGNÓSTICA: Enfisema pulmonar. Pequeños nódulos pulmonares bilaterales de naturaleza indeterminada. Dilatación de aorta ascendente. Fractura conminuta de clavícula derecha. Fracturas costales bilaterales levemente desplazadas según lo descrito.